TC de tórax
Antecedentes: Control tumor renal operado. No se cuenta con tomografías previas.
Hallazgos: Artefacto por movimiento respiratorio, que degrada la calidad de imagen. Vía aérea principal permeable. Pequeño traqueocele posterolateral derecho superior. No se observa focos de condensación ni nódulos pulmonares sospechosos. Dos pequeños nódulos calcificados de 5 mm en el lóbulo medio y de 3 mm en el segmento basal anteromedial del lóbulo inferior izquierdo. No se observa derrame pleural. Grandes vasos del mediastino permeables y de calibre conservado. Corazón de tamaño normal. Linfonodos mediastínicos de tamaño normal. Esqueleto torácico sin lesiones destructivas.
Impresión: Sin evidencia de diseminación secundaria.